Informe de TC de tórax

Hallazgos:
Árbol traqueobronquial principal permeable. Pulmones adecuadamente insuflados, con pequeños focos de opacidad en vidrio esmerilado, de morfología algo redondeada y periféricos, ubicados en segmento posterior del lóbulo superior derecho, língula y segmentos superior y basal lateral del lóbulo inferior izquierdo. El compromiso es menor al 10% del parénquima pulmonar. Superficies pleurales y pericardio sin alteraciones. Corazón de tamaño normal. Grandes vasos mediastínicos de calibre normal. No se observan linfonodos mediastínicos aumentados de tamaño. Algunos linfonodos cervicales inferiores bilaterales prominentes. Esqueleto torácico sin lesiones de aspecto agresivo. Secuela consolidada de fractura del 4º arco costal izquierdo.

Impresión:
Hallazgos sugerentes de neumonía por COVID-19. Adenopatías cervicales inferiores bilaterales.